Tomografía computada de tórax

Hallazgos:
Vía aérea principal permeable. No se observa focos de condensación ni nódulos pulmonares sospechosos. No se observa derrame pleural. Grandes vasos mediastínicos permeables y de calibre conservado. Corazón de tamaño normal. Linfonodos mediastínicos de tamaño normal. No se observa adenopatías axilares. Esqueleto torácico sin lesiones destructivas.

Impresión:
Examen sin evidencias de diseminación de enfermedad de base.